Informe de TC de tórax
Hallazgos: Examen técnicamente adecuado, con buena opacificación de la arteria pulmonar y sus ramas. No se observan defectos de llene endovasculares en el árbol arterial pulmonar compatibles con trombos. Tronco de la arteria pulmonar de 25 mm de diámetro. Relación VD/VI < 1. Ambos valores en rango normal. Grandes vasos mediastínicos sin alteraciones. Se observan calcificaciones parietales a nivel del arco aortico, aorta descendente y en origen de arteria subclavia derecha. Linfonodos mediastínicos de tamaño normal. Corazón de tamaño normal. Resto del examen sin cambios respecto a estudio previo.
Impresión diagnóstica: Examen sin evidencias de tromboembolismo pulmonar actual. Resto del examen sin cambios respecto a TC de torax del 18-05-2013.